TC de tórax

Hallazgos:
Árbol tráqueo-bronquial principal permeable. Grandes vasos mediastínicos de trayecto y calibre normal. Pulmones bien insuflados. Extensa área de consolidación de distribución peribroncovascular en ambos lóbulos superiores asociado a imágenes quisticas de paredes finas que pueden corresponder a neumatocele y areas de atenuación en vidrio esmerilado en el parénquima adyacente. No se observa derrame pleural. No se observa linfonodos mediastínicos aumentados de tamaño. Corazón de tamaño normal. En los cortes que incluyen abdomen superior se observa numerosas hipodensidades nodulares en el parénquima hepático y una en el bazo, menores de 10 mm de diámetro. Vesicula distendida, con calculo en el bacinete.

Impresión:
Los hallazgos son compatibles con cuadro infeccioso diseminado.